Informe de TC de tórax

Descripción de hallazgos:
Árbol tráqueo-bronquial principal permeable. Moderado engrosamiento bronquial y secreciones endoluminales principalmente en lóbulos inferiores que ocupan parcial o totalmente los bronquios bilateralmente. Se asocia a atelectasia y condensaciòn obstructiva del lóbulo inferior izquierdo y atelectasia segmentaria de lóbulo inferior derecho. No se observan masas endoluminales sospechas o nódulos parenquimatosos. Nódulo calcificado de 5 mm en el segmento anterior del lóbulo superior izquierdo. Superficies pleurales y pericardio sin alteraciones. Corazón aumentado de tamaño. Ateromatosis de arterias coronarias. Grandes vasos mediastínicos de trayecto normal, aneurisma de aorta ascendente, mide hasta 50 mm de diámetro transverso y el cayado aórtico hasta 42 mm. Aumento de calibre del tronco de la arteria pulmonar, mide 32 mm. Ateromatosis aórtica y de los troncos supraaórticos. No se observan linfonodos mediastínicos aumentados de tamaño. Cambios degenerativos a nivel de columna lumbar. Sonda enteral con extremo distal en estómago.

Impresión diagnóstica:
Signos inflamatorios bronquiales y abundantes secreciones endoluminales. Atelectasia y condensación obstructiva del lóbulo inferior izquierdo, y parcial periférica en el derecho. Prominencia del tronco de la arteria pulmonar. Aneurisma de la aorta ascendente y el cayado aórtico. Ateromatosis aortica y coronaria.